Hallazgos:
Traquea y bronquios fuentes permeables, con algunas secreciones en el lumen de la tráquea. Tubo endotraqueal con extremo a aproximadamente 49 mm de la carina. Persiste masa sólida heterogénea de contornos lobulados en el lóbulo inferior derecho, sin variaciones significativas de tamaño respecto a estudio previo. Condensación y atelectasia parcial de los lóbulos inferiores. Pequeñas opacidades de relleno alveolar periféricas en el lóbulo superior derecho. Engrosamiento del intersticio axial y de algunos septos, especialmente en los lóbulos inferiores, asociadas a tenues opacidades en vidrio esmerilado bilaterales de distribución central. Pequeños nódulos pulmonares de hasta 4 mm en los lóbulos superiores. Derrame pleural laminar bilateral. No se observa neumotórax. Grandes vasos mediastínicos de trayecto y calibre conservados. Corazón de tamaño conservado. Linfonodos mediastínicos de tamaño normal. Linfonodos hiliares derechos de hasta 11 mm. Catéter venoso yugular derecho con extremo en vena cava superior. Sonda enteral con extremo infradiafragmático. Catéter subcutáneo en la pared toracoabdominal anterior izquierda asociado a algunas burbujas de gas circundantes. Leve enfisema de las partes blandas de la región cervical y supraclavicular izquierda. Vía biliar extrahepática aumentada de calibre hasta 8 mm, asociada a leve dilatación del conducto de Wirsung. Nódulo sólido suprarrenal izquierdo de 11 mm.

Impresión:
Masa sólida del lóbulo inferior derecho de aspecto neoplásico sin cambios. Condensación y atelectasia parcial de los lóbulos inferiores. Algunos signos de edema pulmonar. Derrame pleural laminar bilateral. Adenopatías hiliares derechas. Leve enfisema de las partes blandas de la región cervical y supraclavicular izquierda.